INFORME DE TC DE TÓRAX

DESCRIPCIÓN DE HALLAZGOS:
Signos de hiperinsuflación pulmonar. Árbol traqueo-bronquial principal permeable. Engrosamiento de paredes bronquiales. Pulmones sin imágenes de condensación. Nódulo 3 mm de ubicación central en el lóbulo inferior izquierdo (imagen 148). Bandas atelectásicas basales izquierdas. Leve enfisema centrolobulillar de predominio en lóbulos superiores. Superficies pleurales y pericardio sin alteraciones. Corazón de tamaño normal. Grandes vasos mediastínicos de trayecto y calibre conservado. No se observan linfonodos mediastínicos aumentadas de tamaño. Esqueleto torácico sin lesiones traumáticas ni infiltrativas evidentes.

IMPRESIÓN DIAGNÓSTICA:
Hiperinsuflación pulmonar Enfisema pulmonar. Pequeño nódulo pulmonar izquierdo inespecífico.